Tomografía computada de tórax

Hallazgos:
Árbol tráqueo-bronquial principal permeable. Grandes vasos mediastínicos de trayecto y calibre normal. Pulmones bien insuflados, presenta enfisema centrolobulillar moderado de predominio en lóbulos superiores, y compromiso pulmonar difuso de predominio central caracterizado por opacidades reticulares finas y bronquiectasias por tracción. No se observan signos de edema pulmonar. Leve derrame pleural bilateral, en su aspecto medial a derecha adquiere morfología convexa, lo que puede corresponder a loculacion, y se sugiere caracterizar con estudio contrastado. Adenopatia paratraqueal inferior derecha de 13 mm. Corazón de tamaño normal. Calcificaciones en la válvula aórtica y coronarias Nódulo calcificado de aprox. 16 mm en lóbulo tiroideo izquierdo. Como hallazgo, en cortes abdominales altos se identifica litiasis vesicular.

Impresión:
Los hallazgos descritos en relación al parénquima pulmonar parecieran estar en el contexto de enfisema, con elementos de enfermedad pulmonar difusa con fibrosis, posiblemente secundaria a enfermedad de base. Nódulo tiroideo izquierdo calcificado. Derrame pleural bilateral, con un área convexa a derecha que se sugiere caracterizar con estudio contrastado. Colelitiasis.